Descripción de hallazgos:
Árbol tráqueo bronquial principal permeable. No se observan imágenes de condensación ni nódulos. Derrame pleural bibasal de cantidad leve, asociado a atelectasias pasivas de ambos segmentos basales posteriores de los lóbulos inferiores. Mínimo derrame pericárdico. Corazón de tamaño normal, con visualización del tabique interventricular y contenido cavitario hipodenso que puede estar en contexto de la anemia referida por el diagnóstico clínico. Grandes vasos mediastínicos de calibre y trayecto conservado. No se observan linfonodos mediastínicos aumentados de tamaño. Esqueleto torácico sin lesiones destructivas. Sonda enteral con extremo distal en estómago y catéter venoso subclavio derecho con extremo distal en vena cava superior.

Impresión:
Derrame pleural leve bilateral y atelectasias de los lóbulos inferiores. Mínimo derrame pericárdico.